Informe de TC de tórax
Descripción de hallazgos: Adecuado contraste de arteria pulmonar y ramas principales. Defecto de llene en rama arterial subsegmentaria anterior del lóbulo superior derecho, compatible con trombo. Tronco de la arteria pulmonar mide 31 mm. Corazón aumentado de tamaño en forma global. Dilatación sacular en la región septo-apical del ventrículo izquierdo, que se contrasta en forma tardía y retiene el medio de contraste (antecedente cirugía de Dor). Moderado derrame pericárdico. Extensas calcificaciones en arterias coronarias y signos de cirugía de revascularización miocárdica. Electrodos epicárdicos. Linfonodos mediastínicos levemente aumentados de tamaño hasta 15 mm en la región paratraqueal inferior izquierda. Aorta torácica permeable y de calibre conservado, con extensas placas de ateroma parcialmente calcificadas. Tráquea permeable. Ocupación parcial por secreciones del bronquio fuente izquierdo. Pulmones disminuidos de volumen. Atelectasia parcial de los lóbulos inferiores. Opacidades pulmonares en vidrio esmerilado parcheadas bilaterales y pequeño foco de relleno alveolar en la periferia del lóbulo medio. Leve a moderado derrame pleural bilateral. No se observa neumotórax. Aumento de densidad del tejido adiposo mediastínico anterior, con moderada cantidad de líquido y algunas burbujas de gas, compatible con cambios post quirúrgicos. Enfisema de las partes blandas de la pared toraco-abdominal y cervical a izquierda. Fracturas costales derechas consolidadas. Lesion focal hipodensa renal izquierda de 10 mm. Catéter venoso yugular izquierdo con extremo en vena cava superior. Alambres de cerclaje esternales continuos. Sonda enteral con extremo infradiafragmático.
Impresión diagnóstica: Tromboembolismo pulmonar subsegmentario derecho, sin signos de sobrecarga ventricular. Cardiomegalia. Moderado derrame pericárdico. Dilatación sacular y cambios post quirúrgicos de la región septo-apical del ventrículo izquierdo. Derrame pleural bilateral. Cambios post quirúrgicos del mediastino anterior y signos de cirugía de revascularización miocárdica. Aumento de calibre del tronco de la arteria pulmonar. Ateromatosis cálcica aórtica y arterias coronarias.